Antecedentes: Dolor torácico. Nódulo superior izquierdo operado.
Hallazgos: Vía aérea permeable. Parénquima sin focos de condensación o nódulos sospechosos. Cambios quirúrgicos en el lóbulo superior izquierdo. Pleura normal. Aorta de trayecto y calibre conservado. Arteria pulmonar de calibre normal. Corazón normal. Linfonodos mediastínicos e hiliares de tamaño normal. Esófago sin alteraciones. Estructura ósea sin lesiones. Pared torácica sin hallazgos.
Impresión: Cambios quirúrgicos en el lóbulo superior izquierdo.